TC de tórax
Descripción de hallazgos: Tráquea y bronquios principales permeables. Atelectasias en ambos lóbulos inferiores y língula. Bronquiectasias cilíndricas en ambos lóbulos inferiores. Sin focos de condensación. Múltiples nódulos pulmonares bilaterales calcificados de hasta 5 mm. Opacidades centrolobulillares agrupadas de predominio en lóbulo superior derecho con aspecto de bronquiolitis. Mínimo derrame pleural bilateral mayor a derecha, impresiona no loculado. Pericardio sin alteraciones. Corazón de tamaño normal. Cicatriz adelgazada y con metaplasia adiposa del miocardio antero septal apical. Calcificación severa arterias coronarias. Grandes vasos mediastínicos de trayecto y calibre normales. Placas de ateroma calcificadas en aorta y ramas supraaórticas, con superficie irregular en aorta descendente. Nódulo en língula de 12 mm, parcialmente calcificado. Adenopatía subcarinal de 12 mm y adenopatías cardiofrénicas de hasta 12 mm. Resto de linfonodos mediastínicos hiliares de tamaño normal. Sin lesiones óseas destructivas.
Impresión: Adenopatías subcarinal y pericardiofrénica. Bronquiectasias en ambos lóbulos inferiores pulmonares. Mínimo derrame pleural. Opacidades sugerente de bronquiolitis exudativa de predominio en lóbulo superior derecho. Ateromatosis aórtica y coronaria, secuela de infarto miocárdico antero septal apical.